INFORME DE TC DE TÓRAX
DESCRIPCIÓN DE HALLAZGOS: Árbol tráqueo-bronquial principal permeable. Grandes vasos mediastínicos de trayecto y calibre normal. Pulmones bien insuflados. Bandas atelectásicas subsegmentarias bibasales. Áreas de atenuación en vidrio esmerilado, que comprometen al lóbulo inferior derecho. Nódulo sólido de 5mm en el segmento apicoposterior del lóbulo superior izquierdo. Nódulo sólido de 4 mm en el segmento superior del lóbulo inferior derecho. No se observa derrame pleural. No se observa linfonodos mediastínicos aumentados de tamaño. Corazón de tamaño normal.
IMPRESIÓN: Áreas de vidrio esmerilado en el lóbulo inferior izquierdo, que podría estar en el contexto de un cuadro inflamatorio - infeccioso. Considerar controlar. Pequeños nódulos pulmonares de naturaleza indeterminada. Bandas atelectásicas subsegmentarias bibasales.